Antecedentes clínicos de Ca de páncreas. Se dispone de tomografía computada de abril de 2018 para comparar. Hallazgos. Tráquea y bronquios permeables. Engrosamiento difuso de las paredes bronquiales. Se han agregado múltiples nódulos de distribución al azar y distintos tamaños, de hasta 7 mm. Engrosamiento septal en lóbulo medio y lóbulo inferior derecho, con algunos nódulos. No se han agregado áreas de condensación. Atelectasias en banda en língula y lóbulos inferiores. En el lóbulo inferior derecho en el segmento basal posterior se observa una dilatación bronquial con contenido hipodenso. Se han agregado adenopatías hiliares de hasta 12 mm, subcarinal de 17 mm, paratraqueales superior e inferior derechas de 16 mm, paraesofágica derecha y paraaórtica de 7 mm. Las adenopatías hiliares determinan disminución de calibre de las estructuras broncovasculares, especialmente a derecha. Derrame pleural derecho leve. Arteria pulmonar de calibre normal. Defectos de llene centrales subsegmentarios en el territorio arterial pulmonar del lóbulo medio, língula y apicoposterior del lóbulo superior izquierdo. Corazón de tamaño normal. Escaso derrame pericárdico. Ateromatosis aortocoronaria. Leve dilatación de la aorta ascendente 4.1cm, sin cambios. Leve dilatación de arterias bronquiales superiores desde la aorta descendente al hilio derecho. Glándula tiroides con pequeños nódulos de hasta 5 mm. Se han agregado múltiples lesiones óseas hipodensas con componente de partes blandas costales, en el esternón y en cuerpos vertebrales, varias de ellas fracturadas.
Impresión diagnóstica: Nódulos pulmonares bilaterales, adenopatías hiliares y mediastínicas y lesiones osteolíticas difusas, compatibles con implantes secundarios. Compromiso intersticial nodular leve, que puede corresponder linfangitis. Leve derrame pleural derecho y leve derrame pericárdico. Signos de tromboembolismo pulmonar subsegmentario bilateral de aspecto agudo, sin signos de sobrecarga ventricular derecha. Dilatación de aorta ascendente. Ateromatosis aortocoronaria. Pequeños nódulos tiroideos bilaterales.